TC de tórax
Hallazgos: Vía aérea principal permeable. No se observan focos de condensación ni nódulos de carácter sospechoso. Atelectasias subsegmentarias bibasales, en el lóbulo medio y língula. Engrosamiento septal liso en forma bilateral, predominantemente hacia las bases, con algunas opacidades en vidrio esmerilado bibasales y de distribución difusa. Superficies pleurales y pericardio sin alteraciones. Corazón de tamaño aumentado. Grandes vasos mediastínicos de calibre y trayecto normales, con placas de ateromas en el arco aórtico. Linfonodos mediastínicos de hasta 11 mm en el grupo paratraqueal inferior derecho, sin variaciones significativas con respecto al estudio previo. Esqueleto torácico sin lesiones traumáticas ni infiltrativas evidentes.
Impresión: Signos de edema pulmonar. Cardiomegalia global. Ateromatosis aórtica.